Hallazgos:
Árbol traqueobronquial principal permeable. Se mantienen de similar magnitud las opacidades en vidrio esmerilado de distribución subpleural que comprometen todos los segmentos pulmonares, de predominio en el lóbulo superior derecho y en el aspecto posterior de los lóbulos inferiores, pero se han agregado otras de distribución peribroncovascular perihiliar. Han aumentado las bronquiectasias y bronquiolectasias por tracción y también han aumentado de tamaño las áreas multiquísticas aéreas de lóbulos superiores y segmentos superiores de los lóbulos inferiores. No se identifican nódulos de aspecto sospechoso. Líquido pleural laminar izquierdo. Corazón de tamaño normal. Grandes vasos mediastínicos de trayecto calibre normal. Tronco de la arteria pulmonar mide 26 mm. No se identifican linfonodos mediastínicos mayores de 10 mm, linfonodo hiliar derecho de 13 mm. No se observan lesiones óseas de aspecto agresivo. Lesión focal hepática de aspecto quístico en el lóbulo caudado. Pequeña hernia hiatal por deslizamiento. Clips quirúrgicos perigástricos.

Impresión diagnóstica:
Enfermedad intersticial pulmonar difusa no UIP, con predominio de vidrio esmerilado y algunos elementos de fibrosis, con progresión respecto al estudio previo, pudiera corresponder a una NSIP. Derrame pleural laminar izquierdo. Hernia hiatal.